TC de tórax
Hallazgos: La raíz aórtica es de morfología tricúspide, con velos finos no calcificados. Las medidas de la raíz aórtica son: Anillo: 26 mm. Senos: 44 mm. Unión seno tubular: 37 mm. Aorta ascendente tubular: 47 mm a nivel de la arteria pulmonar. No se demostró disección, hematoma mural ni ulceras penetrantes en la aorta torácica. Finas placas parcialmente calcificadas en el arco aórtico y segmento descendente de la aorta torácica. Tronco de la arteria pulmonar de 28 mm de diámetro. No se observan defectos de llene en el árbol arterial pulmonar compatibles con trombos. Cámaras cardiacas de tamaño conservado, con relación VD/VI < 1. Calcificaciones coronarias. No se observan linfonodos mediastínicos aumentados de tamaño. Superficies pleurales y pericardio sin alteraciones. Árbol traqueo-bronquial principal permeable. Pulmones adecuadamente insuflados, sin imágenes de condensación ni nódulos. Opacidades en vidrio esmerilado y tenues opacidades en árbol en brote en segmento anterior del lóbulo superior derecho. Esqueleto torácico sin lesiones traumáticas ni infiltrativas evidentes.
Impresión diagnóstica: Dilatación de Aorta ascendente, diámetro máximo 47 mm. Ateromatosis aórtica y coronaria. No se observan signos de tromboembolismo pulmonar. Foco de bronquiolitis en lóbulo superior derecho.